Hallazgos:
Árbol tráqueo-bronquial principal permeable. Extenso derrame pleural derecho discretamente menor con respecto a examen previo, sin engrosamiento, nódulos ni realce pleural con el medio de contraste. Presenta un catéter de pigtail en su tercio medio. Atelectasia pasiva de segmentos basales del lóbulo inferior derecho secundario a derrame pleural. Se ha re- expandido el lóbulo medio y parcialmente los segmentos superior y basal anterior del lóbulo inferior derecho. Bandas atelectásicas subsegmentarias basales izquierdas Han aumentado las opacidades en vidrio esmerilado parcheadas en ambos lóbulos superiores. No se observan linfonodos mediastínicos aumentados de tamaño. Grandes vasos mediastínicos de trayecto y calibre normal. Corazón de tamaño normal. Bocio nodular, sin cambios. Signos de daño hepático crónico asociado a varices esofágicas, esplenomegalia y ascitis.

Impresión diagnóstica:
Derrame pleural derecho moderado a severo, de menor cuantía que en examen previo, sin signos de tabicación. Atelectasia pasiva de segmentos basales del lóbulo inferior derecho, asociado al derrame. Opacidades en vidrio esmerilado en ambos lóbulos superiores que pueden tener etiología inflamatoria-infecciosa, las que han aumentado respecto a estudio previo. Bocio. Signos de daño hepático crónico asociado a varices esofágicas, esplenomegalia y ascitis.